Descripción de hallazgos: Pulmones adecuadamente insuflados. Sonda enteral visualizada en esófago. Múltiples focos de condensación peribroncovasculares, con halo en vidrio esmerilado, en la língula y lóbulos inferiores. Áreas de vidrio esmerilado en lóbulo medio, língula y lóbulos inferiores. Engrosamiento de paredes bronquiales hacia lóbulos inferiores. Atelectasias subsegmentarias bibasales. Grandes vasos mediastínicos de trayecto y calibre normales. Tronco arteria pulmonar de 23 mm. Aorta ascendente de 35 mm. Aorta descendente de 25 mm. Ateromatosis aortica. No se observan linfonodos mediastínicos aumentados de tamaño. Contornos hiliares y mediastínicos sin alteraciones. No se observa derrame pleural ni neumotórax. Silueta cardiaca de tamaño normal.
Impresión: Focos de condensación bilaterales, compatibles con bonconeumonia. Áreas de vidrio esmerilado que pudieran estar en contexto del cuadro infeccioso. Atelectasias subsegmentarias bibasales.